TOMOGRAFÍA COMPUTADA DE TÓRAX

Antecedentes clínicos de un síndrome consuntivo. Lesiones focales hepáticas. Búsqueda de primario y estudio de diseminación. Hallazgos. Tráquea y bronquios de calibre normal, permeables. Nódulos pulmonares bilaterales en los distintos segmentos bilaterales, de hasta 8 mm el mayor ubicado en segmento basal posterior del lóbulo inferior derecho. Presentan distribución al azar. Superficies pleurales sin evidencias de derrame. Corazón de tamaño normal. Arteria pulmonar de calibre conservado. Aorta de calibre y trayecto normales, con placas de ateroma calcificadas en las paredes. Vena cava superior y troncos vasculares supraaórticos de calibres normales. Adenopatías de hasta 10 mm paracardíacas derechas. No se identifican otras adenopatías mediastínicas, hiliares ni axilares. Pared torácica conservada. No se identifican lesiones óseas destructivas. Cambios degenerativos de la columna dorsal.

IMPRESIÓN:
Nódulos pulmonares bilaterales y adenopatías paracardiacas derechas.que en el contexto sugieren implantes secundarios. Ateromatosis aórtica.